TC de tórax
Descripción de hallazgos: Tráquea y bronquios permeables, de calibre conservado. En el segmento anterior del lóbulo inferior derecho se observa un nódulo de 13 mm de diámetro, lobulado, no calcificado. En el resto del parénquima se observan otros nódulos de 5 mm o menos, algunos de los cuales corresponden a impactación mucosa de la vía aérea. No se observan focos de condensación. Superficies pleurales normales. Grandes vasos de trayecto y calibre normal. Corazón de tamaño normal. Linfonodos mediastínicos de tamaño normal.
Impresión: Nódulo pulmonar en el lóbulo inferior derecho de aspecto neoplásico. Pequeños nódulos pulmonares de naturaleza indeterminada, algunos de los cuales corresponden a la impactación mucosa de la vía aérea.